TOMOGRAFÍA COMPUTADA DE TÓRAX
HALLAZGOS: Árbol traqueo-bronquial principal permeable. Leve engrosamiento bronquial. Pulmones adecuadamente insuflados, sin imágenes de condensación. Pequeño nódulo sólido de 2 mm en el segmento posterior del LSD (imagen 74), de morfología triangular, que puede corresponder un linfonodo intrapulmonar. Fino retículo periférico en ambos lóbulos superiores asociado a tenues opacidades nodulares en vidrio esmerilado. Trazas de enfisema centrolobulillar y mínimo paraseptal, de predominio en lóbulos superiores. Superficies pleurales y pericardio sin alteraciones. Corazón de tamaño normal. Grandes vasos mediastínicos de trayecto y calibre normales. Algunas placas cálcicas de la pared aórtica. No se observan linfonodos mediastínicos aumentados de tamaño. Adenopatías axilares bilaterales de hasta 14 mm de morfología e hilio graso conservado. Esqueleto torácico sin lesiones traumáticas ni infiltrativas evidentes. Espondilosis dorsal leve.
IMPRESIÓN: Leve enfisema pulmonar, fino retículo y tenues nódulos en vidrio esmerilado periféricos, posiblemente en contexto de enfermedad relacionada al hábito tabáquico. Adenopatías axilares bilaterales, inespecíficas. Ateromatosis aórtica.